Informe de TC de tórax

Hallazgos:
Examen con buena opacificación de la arteria pulmonar y sus ramas. Arterfactos de movimiento que limitan la interpretación del examen. No se observan defectos de llene en el árbol arterial pulmonar compatibles con trombos. Tronco de la arteria pulmonar de 25 mm de diámetro. Cámaras cardiacas de tamaño conservado, con relación VD/VI < 1. Grandes vasos mediastínicos sin alteraciones. Ateromatosis aórtica y coronaria. No se observan linfonodos mediastínicos aumentados de tamaño. Superficies pleurales y pericardio sin alteraciones. Árbol traqueo-bronquial principal permeable. Pulmones adecuadamente insuflados, sin imágenes de condensación ni nódulos. Atelectasias en ambas bases mayores a derecha. Fractura del húmero proximal derecho con rasgo transverso en el cuello quirúrgico, cabalgada con ascenso de aproximadamente 30 mm y desplazamiento hacia medial 16 mm del fragmento distal, asociada fractura conminuta de la tuberosidad mayor. Se identifican aumento de volumen del los músculos pectorales y deltoides del lado ipsilateral y aumento de densidad del tejido adiposo mamario derecho.

Impresión:
Examen sin evidencias de tromboembolismo pulmonar. Ateromatosis aórtica. Fractura de húmero proximal, cabalgada y desplazada.